Informe de TC de tórax

Descripción de hallazgos:
Arteria pulmonar adecuadamente contrastada. Presenta mayor calibre que la aorta ascendente, mide 2.9 cm a nivel del tronco. Se observa defectos de llene en las ramas para el segmento apical y posterior del lóbulo superior, y basal posterior de lobulo inferior a derecha, y en segmento lingular superior, compatibles con trombos. Aorta de calibre conservado. Existe una comunicación entre la cara inferior del itsmo aortico y el tronco de la arteria pulmonar de 8mm. de largo, que mide 7 mm por el lado aortico y 2 mm. por el pulmonar, y un fino jet de sangre menos contrastada desde la aorta hacia la arteria pulmonar. Corazón de tamaño normal, VD/VI menor de 1. No se observan adenopatías mediastínicas. Tráquea y bronquios principales permeables. Pequeño nódulo calcificado en el segmento superior del lóbulo inferior derecho, se observa otro nódulo de 3 mm en ubicación subpleural en relación a la cisura mayor derecha. No se observan focos de condensación ni derrame pleural. Banda atelectásica basal derecha. Aumento de partes blandas prevertebral en relación a T10 y T11, con una calcificación en su espesor. No se observa disminución del espacio discal ni erosiones de las plataformas vertebrales.

Impresión:
Tromboembolismo pulmonar de nivel segmentario. Signos de hipertensión pulmonar asociado a ductus arterioso persistente. Aumento de partes blandas prevertebrales, que se sugiere estudiar dirigidamente con RM de columna para mejor caracterización.